INFORME DE TC DE TÓRAX

HALLAZGOS:
Traquea y bronquios principales permeables. Opacidades nodulares espiculadas bi apicales mayores a derecha, con calcificaciones a izquierda que generan retracción del parénquima y bronquios adyacentes, de aspecto residual. Se observan en el LID al menos 3 nódulos con calcificación central, el mayor en el segmento basal posterior que mide 11 mm. Leve enfisema centrolobulillar de predominio en lóbulos superiores. No se observa derrame pleural. No se observa linfonodos mediastínicos aumentados de tamaño. Linfonodos hiliares derechos y subcarinales calcificados. Grandes vasos mediastínicos de trayecto y calibre normal. Placas ateromatosas calcificadas aorticas. Corazón de tamaño normal. Pericardio sin alteraciones. Nódulos tiroideos hipodensos heterogéneos bilaterales, el mayor a izquierda mide 34 mm. Lesión focal hepática calcificada de 12 mm en le segmento VII. Aumento difuso de la densidad del tejido subcutaneo compatible con edema.

IMPRESIÓN:
Opacidades nodulares calcificadas bilaterales de predominio apical de aspecto residual. Enfisema pulmonar. Ateromatosis aortica. Nódulos tiroideos que se sugiere estudiar en forma dirigida.